Hallazgos: Árbol tráqueo-bronquial principal permeable. Persiste tenue dilatación bronquial en lóbulos inferiores. No se observa imágenes de condensación. Los nódulos descritos en el lóbulo inferior derecho (imágenes 245 y 235) miden respectivamente 8 y 13 mm, sin cambios. El nódulo subpleural del lóbulo inferior izquierdo mide 4 mm (imagen 223), sin cambios. Otros pequeños nódulos bilaterales de hasta 4 mm. No han aparecido nuevos nódulos. Superficies pleurales sin alteraciones. No se observa derrame. Corazón de tamaño normal. No se observa derrame pericárdico. Grandes vasos mediastínicos de calibre y trayecto normal. Ateromatosis calcificada aorto-coronaria. Linfonodo prevascular de hasta 6 mm sin cambios. Cambios degenerativos en la columna dorsal.
Impresión: Nódulos pulmonares bilaterales estables, de naturaleza indeterminada. Ateromatosis aortica y de arterias coronarias.